Hallazgos: Tráquea y vía aérea principal permeable. Bronquios centrales de grosor normal. Opacidades de relleno alveolar parcheadas, bilaterales, de predominio periférico, asociado a engrosamiento septal y patrón perilobular. Se asocian a escasos focos de aumento de densidad en vidrio esmerilado. No se observa derrame pleural o neumotórax. Nódulo pulmonar de 4 mm en el segmento posterior del lóbulo superior derecho. Corazón aumentado de tamaño. El tronco de la arteria pulmonar mide 31 mm. La aorta ascendente mide 29 mm y la descendente 26 mm a este mismo nivel. No se observa derrame pericárdico. No se identifican adenopatías mediastínicas. Mínimo neumomediastino.
Impresión: Enfermedad del espacio aéreo multifocal. En el contexto del paciente sugiere una neumonia viral con focos de neumonia organizada. Dilatación del tronco de la arteria pulmonar.